ANTECEDENTES CLÍNICOS: Shock séptico. Se compara con última tomografía del 15 abril de 2019.
HALLAZGOS: Vía aérea principal permeable. Se ha resuelto la condensación nodular del lóbulo superior izquierdo y ha disminuido significativamente el foco de condensación del segmento basal anterior del lóbulo inferior derecho. Leve engrosamiento septal bibasal y en el lóbulo superior izquierdo. Sin derrame pleural ni pericárdico. Grandes vasos mediastínicos permeables y de calibre normal. Leve aumento de densidad de las partes blandas adyacentes al segmento intratorácico de la vena yugular interna izquierda, de aspecto inflamatorio. Corazón de tamaño normal. Linfonodos cervicales inferiores izquierdos levemente aumentados de tamaño, sin cambios significativos y adenopatía hiliar izquierda de 13 mm, mayor que en examen previo. Catéter yugular derecho con extremo distal en vena cava superior. Sin lesiones óseas de carácter agresivo.
IMPRESIÓN: Resolución de la condensación nodular del lóbulo superior izquierdo y significativa disminución de tamaño la condensación del lóbulo inferior derecho. Leve engrosamiento septal, inespecífico. Pequeñas adenopatías cervicales inferiores izquierdas e hiliar derecha.